Tomografía computada de tórax

Hallazgos:
Engrosamiento pleural, disminución de volumen y bronquiectasias en la región apical del lóbulo superior izquierdo, de aspecto secuelar. Granuloma calcificado en el lóbulo inferior izquierdo y otro en el lóbulo inferior derecho. En el lóbulo medio se visualiza un pequeño nódulo de 5 mm adyacente a la cisura. Nódulo de 4 mm en el segmento lateral del lóbulo inferior y nódulo de 2 mm adyacente a este último. Nódulo de 3 mm en el segmento posterior del lóbulo inferior izquierdo. Grandes vasos de configuración y calibre conservado. Ateromatosis aórtica y de arterias coronarias. Corazón de tamaño normal. No se observa linfonodos hiliares o mediastínicos aumentados de tamaño.

Impresión diagnóstica:
Cambios cicatriciales en el lóbulo superior izquierdo, asociado a bronquiectasias. Pequeños nódulos pulmonares de aspecto tomográfico indeterminado, que se sugiere controlar. Granulomas calcificados sin significado patológico. Ateromatosis aórtica y de arterias coronarias.